Informe de TC de tórax
Descripción de hallazgos: Examen técnicamente adecuado, con buena opacificación de la arteria pulmonar y sus ramas. No se observan defectos de llene en el árbol arterial pulmonar compatibles con trombos. Tronco de la arteria pulmonar de 29 mm de diámetro. Cámaras cardiacas de tamaño conservado, con relación VD/VI < 1. Grandes vasos mediastínicos sin alteraciones. La aorta ascendente mide 29 mm. Placas de ateroma calcificadas. En aorta torácica y coronarias. Adenopatía paratraqueal inferior derecha de 12 mm. Linfonodos hiliares derechos calcificados. Superficies pleurales y pericardio sin alteraciones. Árbol traqueo-bronquial principal permeable. Pulmones adecuadamente insuflados, con un pequeño foco de relleno alveolar lingular, asociado a discreto vidrio esmerilado difuso.. Múltiples nódulos pulmonares sólidos bilaterales, los mayores de 11 mm en el segmento basal posterior derecho y de 5 mm en el segmento basal lateral izquierdo. Esqueleto torácico sin lesiones traumáticas ni infiltrativas evidentes. Riñones disminuidos de tamaño, con parénquima adelgazado y calcificaciones parenquimatosas, compatibles con nefropatía crónica.
Impresión diagnóstica: Examen sin evidencias de tromboembolismo pulmonar. Pequeña condensación lingular, asociado a discreto vidrio esmerilado difuso, inespecífico. Múltiples nódulos pulmonares bilaterales, sugerentes de implantes secundarios. Adenopatía mediastínica, inespecífica. Ateomatosis cálcica aórtica y coronaria. Nefropatía crónica.